Informe de TC de tórax

Hallazgos:
Aorta torácica permeable y de calibre conservado, sin imágenes parietales hiperdensas ni flap de disección. Circulación arterial pulmonar principal permeable, sin imágenes de trombos. Cámaras cardíacas de tamaño normal. No se observa linfonodos mediastínicos aumentados de tamaño. No se observa derrame pleural. Vía aérea principal permeable. No se observa focos de condensación ni nódulos pulmonares sospechosos. Atelectasias subsegmentarias basales izquierdas. Esqueleto torácico sin lesiones destructivas.

Impresión:
Examen sin hallazgos patológicos.